TC de tórax
Hallazgos: Se logra un adecuado contraste de la arteria pulmonar y de sus ramas principales. Defecto de llene y dilatación en las ramas para los segmentos basal posterior y basal medial del lóbulo inferior derecho, compatibles con trombos. El tronco de la arteria pulmonar es de calibre normal, mide 22 mm. Corazón levemente aumentado de tamaño, con una relación VD/VI mayor a 1. Grandes vasos mediastínicos de trayecto y calibre normales, con algunas placas de ateroma calcificadas en la aorta descendente. Tráquea y bronquios principales permeables. En el segmento ápico-posterior del lóbulo superior izquierdo se identifica dos opacidades nodulares en vidrio esmerilado de 11 mm y otra similar de 6 mm en el segmento anterior del lóbulo superior izquierdo. Dos nódulos tenues de 4 y 6 mm en el segmentos lingular inferior. Atelectasia subtotal del lóbulo medio. No se observa derrame pleural. No se identifica linfonodos mediastínicos aumentados de tamaño.
Impresión diagnóstica: Tromboembolismo pulmonar en segmentos basal posterior y basal medial del lóbulo inferior derecho. Signos de sobrecarga ventricular derecha. Opacidades nodulares en vidrio esmerilado en el lóbulo superior izquierdo de carácter indeterminado, que se sugiere controlar en 2 meses. Ateromatosis cálcica aórtica.